Informe de TC de tórax

Descripción de hallazgos:
Árbol traqueo-bronquial principal permeable. Pulmones sin imágenes de condensación. Nódulo de 4mm en el segmento anterior del lóbulo superior derecho. (Imagen 45) Nódulos en vidrio esmerilado de 4 mm en segmento basal lateral del lóbulo inferior izquierdo (imagen 112) y de 6 mm en segmento basal posterior derecho (imagen 97). Nódulos en vidrio esmerilado de 3mm en segmento basal lateral (Imagen 102) y de 4mm en segmento basal posterior del lóbulo inferior derecho (Imagen 117) Bandas atelectásicas subsegmentarias en lóbulo medio y língula. Superficies pleurales y pericardio sin alteraciones. Corazón de tamaño normal. Calcificaciones en plano valvular aórtico y mitral. Grandes vasos mediastínicos de trayecto y calibre normales. El tronco de la arteria pulmonar mide 29mm de diámetro. Placas ateromatosas calcificadas aórticas. Múltiples imágenes nodulares y otras tubulares tortuosas en la región supraclavicular izquierda y en todo el mediastino posterior, destacando una de 26mm de diámetro a nivel supraclavicular. Esqueleto torácico sin lesiones de aspecto agresivo.

Impresión:
Nódulos pulmonares bilaterales de naturaleza indeterminada. Nódulos supraclaviculares izquierdos y mediastínicos posteriores que pueden corresponder a várices y/o a adenopatías. Se sugiere complementar con estudio contrastado para mejor caracterización. Ateromatosis aórtica.